Tomografía computada de tórax
Hallazgos: Árbol traqueo bronquial principal permeable. No se observan imágenes de condensación. No se identifican nódulos de aspecto sospechoso, mayores a 4 mm. No se observa derrame pleural. Corazón de tamaño normal. Pericardio sin alteraciones. Grandes vasos mediastínicos de trayecto y calibre conservado. No se observan adenopatías mediastínicas. No se observan lesiones óseas traumáticas ni destructivas en el esqueleto óseo torácico. Glándula tiroides aumentada de forma difusa de tamaño, de predominio hacia el lóbulo derecho, que se extiende al tórax superior y desplaza- comprime levemente la tráquea. Esteatosis hepática difusa.
Impresión diagnóstica: Bocio, con discreta proyección intratorácica del lóbulo derecho.